Informe de TC de tórax

Descripción de hallazgos:
Tronco de la arteria pulmonar de 22 mm de diámetro. Múltiples trombos segmentarios y subsegmentarios bilaterales, de ubicación perifèrica Árbol tráqueo-bronquial principal permeable. Pulmones bien insuflados, sin imágenes de condensación. Nódulo sólido de 3 mm y opacidad nodular semisólida de 5 mm en el segmento superior del lóbulo inferior derecho. Nódulo de 2 mm en el segmento basal lateral del lóbulo inferior derecho. Nódulo de 2 mm en el segmento superior del lóbulo inferior izquierdo. Atelectasia subsegmentarias del lóbulo inferior izquierdo. Derrame pleural bilateral de leve cuantía, mayor a izquierda. No se observa linfonodos mediastínicos aumentados de tamaño. Corazón de tamaño normal. Grandes vasos mediastínicos de trayecto y calibre normales. Nódulo de 5 mm en el lóbulo tiroideo izquierdo. Dudoso trombo en la vena yugular interna derecha. Multiples lesiones focales hepàticas compatibles con implantes secundarios.

Impresión diagnóstica:
Tromboembolismo pulmonar bilateral con signos de cronicidad. Nódulos pulmonares y opacidad nodular pulmonar de naturaleza indeterminada. Se sugiere controlar. Derrame bilateral de leve cuantía. Nódulo tiroideo. Dudoso trombo yugular interno derecho